Tomografía computada de tórax
Hallazgos: Árbol tráqueo-bronquial principal permeable. Grandes vasos mediastínicos de trayecto normal. Aorta ascendente mide 37 mm de diámetro y la descendente 25 mm. Calcificaciones parietales aórticas y coronarias. El tronco de la arteria pulmonar mide 33 mm. Pulmones bien insuflados. Focos de ocupación del espacio aéreo en ápex bilateral asociado a numerosos nódulos adyacentes, los cuales también se observan en otras ubicaciones y lóbulos, sin embargo son más numerosos en las regiones apicales. Su distribución es perilinfática con varios de ellos subpleurales. Sus diámetros varían entre 4 y 8 mm. Focos de condensación en segmento superior del lóbulo inferior derecho izquierdo y segmento ápicoposterior del lóbulo superior izquierdo, con algunos focos nodulares adyacentes. Derrame pleural bilateral de leve cuantía. No se observa neumotórax. Linfonodos mediastínicos aumentados de tamaño. Adenopatía hiliar derecha de 13 mm. Cardiomegalia. Pericardio sin alteraciones.
Impresión diagnóstica: Focos de ocupación del espacio aéreo apical bilateral asociado a numerosos nódulos que plantean el diagnóstico de una neumoconiosis. Focos de condensación izquierdos que pueden estar en contexto inflamatorio-infeccioso. Adenopatías hiliares y mediastínicas. Leve derrame pleural bilateral. Cardiomegalia. Signos de hipertensión pulmonar. Ateromatosis calcificada aórtica y coronaria.